INFORME DE TC DE TÓRAX
DESCRIPCIÓN DE HALLAZGOS: Examen limitado por artefacto de movimiento respiratorio y adquisición en espiración. Vía aérea central permeable. Tubo traqueal con extremo a 3 cm. de la carina. Condensación y atelectasia parcial del lóbulo inferior derecho y de la totalidad del lóbulo inferior izquierdo. Broncograma mucoso izquierdo y secreciones bronquiales. Derrame pleural laminar bilateral. No se observa neumotórax. Aorta torácica de calibre conservado, sin imágenes espontáneamente hiperdensas parietales ni Flap de disección. Origen de los troncos supra aórticos, tronco celiáco y arteria mesentérica superior permeables. Tronco de la arteria pulmonar de calibre normal, sin trombos en ramas principales. Aumento de diámetro del ventrículo izquierdo. Leve cantidad de líquido pericárdico. Linfonodos mediastínicos de tamaño normal. Sonda enteral con extremo infradiafragmático. Fracturas costales izquierdas no desplazadas. Catéter yugular derecho con extremo en vena subclavia izquierda.
IMPRESIÓN DIAGNÓSTICA: No se observan signos de enfermedad aórtica aguda. Condensación y atelectasia de los lóbulos inferiores mayor a izquierda. Leve derrame pericárdico y derrame pleural laminar.